Hallazgos: Árbol tráqueo-bronquial principal permeable. Grandes vasos mediastínicos de trayecto y calibre normal. Placas pleurales calcificadas bilaterales en segmentos anteriores de ambos lóbulos superiores. Nódulo pulmonar de 3 mm en el segmento apical del lóbulo superior derecho, sin cambios en relación a exámen previo. Leve cantidad de enfisema paraseptal, de predominio en lóbulos superiores. Bandas atelectásicas bibasales. No se observa derrame pleural. No se observa linfonodos mediastínicos aumentados de tamaño. Linfonodos paracardiacos derecho de hasta 5 mm, con leve disminución de tamaño en relación a examen previo. Linfonodo en cadena mamaria interna izquierda de 7mm, que se visualiza en examen previo, sin cambios. Corazón de tamaño normal. Ateromatosis aórtica. Hernia hiatal por deslizamiento. Reservorio de quimioterapia derecho con catéter ingresado por vía subclavia derecha, con extremo distal en vena cava superior. No se observan lesiones óseas.
Impresión: Control Ca periampular, sin cambios significativos respecto a TC previa.